TC de tórax

Hallazgos:
Tráquea y bronquios principales permeables. En el parénquima pulmonar no se observan nódulos, signos de enfermedad intersticial ni focos de condensación. Superficies pleurales normales. En el mediastino los grandes vasos presentan configuración y calibre normal. Ateromatosis aórtica. Corazón de tamaño conservado. Linfonodos mediatínicos de tamaño normal.

Impresión diagnóstica:
Examen sin hallazgos sugerentes de diseminación secundaria intratorácica.